TC de tórax
Hallazgos: Vía aérea principal permeable. No se observan imágenes de condensación. Fenómenos atelectásicos en el lóbulo inferior izquierdo de aspecto residual. No se observa derrame pleural ni neumotórax. Grandes vasos mediastínicos de trayecto y calibre conservados. Corazón de tamaño normal. Ascenso gástrico al tórax, con suturas metálicas en anastomosis gastroesofágica. Dilatación y contenido líquido-aéreo en el esófago proximal. Linfonodos mediastínicos aumentados de tamaño. A nivel subaórtico y subcarinal no han variado significativamente de tamaño (los mayores de 17 y 20 mm, respectivamente). En la región paratraqueal inferior izquierda hacia la periferia hay algunos linfonodos de mayor tamaño que en examen previo (actualmente miden 9 y 11 mm y previamente medían 5 mm.). Adenopatías supraclaviculares izquierdas, que en conjunto miden 32 mm en su eje mayor (previamente se identificaba una única adenopatía de 16 mm en su eje mayor). Tiroides levemente aumentada de tamaño, con algunos nódulos hipodensos a derecha de hasta 10 mm. Reservorio de quimioterapia en pared torácica anterior izquierda con catéter con extremo en vena cava superior.
Impresión diagnóstica: Adenopatías mediastínicas y supraclaviculares izquierdas de mayor tamaño que en examen previo. Bocio nodular sin cambios.